Hallazgos:
Situs solitus visceral y atrial. Isomerismo bronquial izquierdo. Concordancia atrio-ventricular y ventrículo-arterial. Corazón globalmente aumentado de tamaño. Dispositivo metálico en septum interauricular, posiblemente por cierre de CIA. Cambios de aspecto post quirúrgicos en la región del infundibulo del ventrículo derecho y del tronco de la arteria pulmonar, que a nivel de la insercion valvular mide 41 mm. Aumento de calibre de las ramas principales arteriales pulmonares, a izquierda mide 34 mm. Ramas de la arteria pulmonar confluentes a ambos lados, asimetricas por marcado menor tamaño a derecha. No se observa derrame pericárdico. Vena cava superior izquierda persistente que drena al seno coronario. Con presencia de vena innominada de calibre normal. Aorta permeable y de calibre conservado, con leve cabalgamiento en relación a la arteria pulmonar. Venas pulmonares izquierdas drenando en aurícula izquierda. Drenaje venoso pulmonar derecho anomalo, no hay drenaje hacia la AI, y este se produce a traves de una vena vertical que drena a vena cava inferior infrahepatica, esta vena llega a un calibre de 11 mm, pero en su segmento distal se estenosa a 5 mm. A la AD drena una vena cava inferior que recibe a las hepaticas, e impresiona interrumpida a nivel intrahepatico. Vena cava inferior infrarenal derecha, recibe a las dos venas renales principales, hay ademas venas renales accesorias a cada lado hacia la vena ácigos, la cual se encuentra aumentada de calibre , no tiene cayado y drena en la vena cava superior derecha. Vía aérea principal permeable. Pulmón derecho disminuido de volumen, recibe una gran rama colateral sistemico pulmonar que se origina en el aspecto anterior de la aorta abdominal supra-renal a la altura del tronco celíaco. No se observa derrame pleural ni neumotórax. Alambres de cerclaje de esternotomía continuos, estrecho contacto de pared libre y cono del VD con el esternon a nivel de los tres alambres caudales.

Impresión diagnóstica:
Pulmon derecho hipoplasico, con drenaje venoso anómalo hacia vena cava inferior. Gran colateral arterial sistemico pulmonar a derecha. Aparente interrupcion de la VCI infrahepatica. VCS izquierda persistente. Signos de hipertensión pulmonar.